TOMOGRAFÍA COMPUTADA DE TÓRAX

HALLAZGOS:
Adecuado contraste de la arteria pulmonar y sus ramas principales. Defecto de llene en el origen de las ramas para los segmentos basales del lóbulo inferior derecho, que se extiende hacia las arterias para el segmento basal lateral y basal posterior, compatibles con trombos, de menor tamaño que en estudio previo. Defecto lingular inferior sin variación. No se ve nuevos trombos. Ha aparecido una condensación lobar inferior izquierda, con impactacion mucosa bronquial a nivel segmentario, y angiograma presente lo que sugiere foco neumonico y no infarto pulmonar. El tronco de la arteria pulmonar es de calibre normal, mide 16 mm. Corazón aumentado de tamaño, con una relación ventrículo derecho-ventrículo izquierdo menor a uno. Grandes vasos mediastínicos de trayecto y calibre conservados, con extensas placas de ateroma calcificadas en la aorta, troncos supraaórticos y arterias coronarias. Tráquea y bronquios principales permeables, con tubo traqueal con extremo distal a aproximadamente 5,6 cm de la carina. Nodulo calcificado de 12 mm en el segmento superior del lóbulo inferior izquierdo, benigno. Derrame pleural bilateral, mayor a izquierda. No se identifica linfonodos mediastínicos aumentados de tamaño. Derrame pericárdico laminar. Vía venosa central yugular izquierda, con extremo distal en vena cava superior. Suturas metálicas de esternotomía continuas. Colección liquida laminar retroesternal.

IMPRESIÓN DIAGNÓSTICA:
Tromboembolismo pulmonar basal derecho, sin signos de sobrecarga ventricular, de leve menor cuantia que en estudio previo. Foco de condensación del lóbulo inferior izquierdo. Derrame pleural bilateral. Cardiomegalia. Ateromatosis cálcica de aorta, troncos supraaórticos y arterias coronarias.